TC de tórax
Descripción de hallazgos: Árbol traqueobronquial principal permeable. No se observan imágenes de condensación. Se han resuelto las opacidades subpleurales posteriores y en vidrio esmerilado visibles en estudio previo. Pequeña opacidad nodular periférica en lóbulo superior izquierdo (imagen 76) de aspecto residual. Tampoco se observa neumotórax. No se observan nódulos sospechosos. Superficies pleurales y pericardio sin alteraciones. Grandes vasos mediastínicos de calibre y trayecto normales. Corazón de tamaño normal. No se observan linfonodos mediastínicos ni hiliares aumentadas tamaño. Por fenómenos de consolidación se ha hecho evidente una fractura no desplazada del arco anterior de la segunda costilla izquierda.
Impresión diagnóstica: Fractura costal no desplazada en consolidación. Resolución opacidades pulmonares y neumotórax izquierdo. Opacidad periférica de aspecto residual en lóbulo superior izquierdo.